TC DE TÓRAX
HALLAZGOS: Tráquea permeable. Conglomerado de adenopatías hipervasculares con centro hipodenso que comprometen el mediastino y ambos hilios pulmonares, determinan leve disminución de calibre de la tráquea distal, comprimen el cayado de la vena ácigos y aspecto posterior de la vena cava superior, sin poder descartar invasión del lumen, también comprimen las ramas principales de la arteria pulmonar y los bronquios fuentes, el izquierdo invadido por estas estructuras, lo que se asocia a atelectasia de la língula. Estas masas también infiltran las venas pulmonares inferior derecha y superior izquierda. Adenopatía paratraqueal superior derecha hipervascular de 26 mm. No se observa focos de condensación. Nódulos y masas pulmonares sólidos bilaterales también hipervasculares, de distintos tamaños y distribución aleatoria, la mayor en el segmento basal posterior del lóbulo inferior derecho de 35 mm. No se observa neumotórax ni derrame pleural. Aorta torácica permeable. Corazón de tamaño normal. No se observa derrame pericárdico. Fractura no desplazada del quinto arco costal lateral derecho. Otros nódulos hipervasculares en el espesor de los músculos escapulares bilaterales de hasta 27 mm. En el abdomen se observa un nódulo hipervascular de 31 mm exofítico en el riñón izquierdo, otro nódulo con las mismas características adosado la cápsula hepática del lóbulo izquierdo de 19 mm, otros nódulos suprarrenales bilaterales de similares características, el mayor derecho de 16 mm y varios nódulos en el páncreas. Cálculo calcificado de 9 mm en el seno renal izquierdo.
IMPRESIÓN: Conglomerado adenopático mediastínico e hiliar bilateral, según lo descrito, nódulos pulmonares bilaterales, nódulos de la cápsula hepática, músculos escapulares, glándulas suprarrenales y pancreáticos, de aspecto secundario. Nódulo hipervascular renal izquierdo con caracteres de un carcinoma de células renales. Fractura costal derecha. Nefrolitiasis izquierda no obstructiva.